TC de tórax

Descripción de hallazgos:
Vía aérea principal permeable. Persisten pequeñas bronquiectasias en el lóbulo inferior derecho y leve engrosamiento bilateral de las paredes bronquiales, sin cambios. Algunas densidades nodulares centrolobulillares mal definidas en las regiones apicales de los lóbulos superiores, mayor a derecha, de menor cuantía que en examen previo, Imágenes quísticas del lóbulo superior derecho sin cambios. No se observa nódulos pulmonares sospechosos. Banda parenquimatosa de aspecto cicatricial en el lóbulo medio. No se observa focos de condensación ni derrame pleural. Grandes vasos mediastínicos de trayecto conservado. Persiste pequeña saliente de perfil sacular en la pared lateral del arco aórtico, aparentemente sin cambios en este estudio no contrastado. Corazón de tamaño normal. Calcificaciones coronarias. Los linfonodos supraclaviculares, axilares, hiliares derechos y mediastínicos previamente descritos han disminuido discretamente de tamaño, a modo de ejemplo el de mayor tamaño en el región axilar izquierda mide 16 mm y medía 19 mm y el mayor en el mediastino en ubicación paratraqueal inferior derecha, mide 9 mm y medía 11 mm. Esqueleto torácico sin lesiones destructivas. Pequeña hernia hiatal por deslizamiento.

Impresión:
Leve disminución de tamaño de las adenopatías supraclaviculares, axilares y mediastínicas. Resto del examen sin variaciones significativas.